Hallazgos: Aorta torácica de calibre normal en todos sus segmentos, con diámetro máximo de 31 mm en aorta ascendente. Leve cantidad de calcificaciones parietales en región sinusal, aorta ascendente, arco y aorta descendente. Troncos vasculares supraaórticos de origen convencional y calibre habitual, sin calcificación significativa. Corazón de tamaño normal. Calcificaciones en vasos coronarios. Pericardio fino, sin derrame ni adherencia fijas a la pared anterior del tórax. Distancia amplia del borde posterior del cuerpo y xifoides esternal a la pared del ventrículo derecho, con distancia mínima de 15 mm. Tráquea y bronquios principales permeables. Escasas secreciones traqueales. No se observan imágenes de condensación, derrame pleural ni nódulos pulmonares sospechosos. Trazas de enfisema centrolobulillar, paraseptal apical y bula lingular de hasta 27 mm. Tronco de la arteria pulmonar de calibre normal, mide 20 mm. No se observan adenopatías mediastínicas. Esqueleto torácico sin lesiones agresivas. Imágenes densas de cálices renales, que pueden corresponder a eliminación tardía de medio de contraste endovenoso.
Impresión: Enfermedad ateromatosa de vasos coronarios. Ateromatosis aórtica, con leve calcificación en aorta ascendente. Enfisema pulmonar leve.